TC DE TÓRAX

HALLAZGOS:
Árbol traqueo bronquial principal permeable. Grandes vasos mediastínicos de trayecto y calibre normal. Insuflación pulmonar adecuada. Secuelas de neumonitis actínica en el lóbulo superior derecho. Los nódulos pulmonares no presentan cambios de tamaño. No se han agregado nuevos nódulos pulmonares. No se observa derrame pleural. No se observa linfonodos mediastínicos aumentados de tamaño. Cámaras cardíacas de tamaño normal.

IMPRESIÓN:
Pequeños nódulos pulmonares de naturaleza indeterminada, sin cambios de tamaño. Secuelas de neumonitis actínica en el lóbulo superior derecho.